Descripción de hallazgos: Examen limitado por artefacto de movimiento. Árbol traqueo-bronquial principal permeable. Sonda enteral avanzada hasta el cuerpo gástrico. Leve engrosamiento bronquial perihiliar bilateral. Pulmones hipoinsuflados. Atelectasias pasivas de ambos lóbulos inferiores. Leve derrame pleural derecho, regresión del derrame pleural izquierdo. Catéteres multipropósito con extremos distales en ambos recesos costofrénicos posteriores respectivamente. Corazón aumentado de tamaño. Marcapasos en la región pectoral izquierda con electrodos continuos sin cambios de posición. No identifican colecciones ni aumento de la atenuación de la grasa adyacente. Grandes vasos mediastínicos de trayecto y calibre normales. Pequeñas placas de ateroma calcificadas en el arco aórtico. Extremo distal de la vía venosa derecho en la vena subclavia ipsilateral. Ha disminuido el derrame pericárdico que actualmente es leve. Tubo de drenaje mediastínico. Enfisema subcutáneo y en el espesor de la pared costal anterior en relación a su trayecto. No se observa colecciones. Linfonodos mediastínicos de hasta 11 mm de diámetro. Disminución de altura del cuerpo vertebral de L1 compatible con fractura por aplastamiento. Moderados cambios degenerativos de la columna dorsal.
Impresión: Atelectasias pasivas de ambos lóbulos inferiores. Derrame pleural derecho leve. Derrame pericárdico de leve menor cuantía que en estudio previo. Electrodo de marcapasos sin cambios de posición.